Tomografía computada de tórax
Descripción de hallazgos: Árbol tráqueo-bronquial principal permeable. Grandes vasos mediastínicos de trayecto y calibre normal. Ateromatosis cálcica aórtica. Pulmones bien insuflados, sin imágenes de condensación. Pequeñas bandas atelectásicas subsegmentarias bibasales. Granulomas calcificados benignos bilaterales. Nódulos no calcificados: Segmento anterior del LSD de 2 mm. Segmento lateral del LID de 4 mm Segmento basal lateral del LII de 3 mm. Língula de 2 mm. No se observa derrame pleural. No se observa linfonodos mediastínicos aumentados de tamaño. Corazón de tamaño normal.
Impresión diagnóstica: Pequeños nódulos pulmonares de naturaleza indeterminada. Nódulos pulmonares calcificados benignos Ateromatosis cálcica aórtica